Informe de TC de tórax

Descripción de hallazgos:
Pequeño nódulo pulmonar en el segmento ápico posterior del lóbulo superior izquierdo de 4.5 mm, sin cambios al comparar con estudios previos. No se observan otros nódulos ni focos de consolidación. Grandes vasos de configuración y calibre normal. Corazón de tamaño normal. Linfonodos mediastínicos sin alteración.

Impresión diagnóstica:
Pequeño nódulo en el lóbulo superior izquierdo, sin cambios.